TC de tórax

Descripción de hallazgos:
Tubo traqueal a menos de 2 cm de la carina. Tráquea y bronquios principales permeables. Atelectasias planas en ambas bases pulmonares, no observo focos de condensación, masas ni nódulos pulmonares. En el mediastino el corazón y los grandes vasos son de calibre y trayecto normal, hay un catéter venoso bien posicionado, no hay adenopatías. Derrame pleural laminar bilateral. No observo derrame pericárdico.

Impresión:
Sin evidencias de lesión neoplásica.